Hallazgos:
Se instalado PICC line izquierdo con extremo distal en unión cavo atrial, sin defectos de llene. Vía aérea principal permeable. No han aparecido focos de condensación. Las opacidades en banda y otras en vidrio esmerilado periféricas algo nodulares y mal definidas mantienen similar distribución y menor densidad. Leve enfisema pulmonar paraseptal y trazas de centroacinar, sin variación. Leve derrame pleural derecho, no visible en examen previo. No se observa derrame pleural izquierdo ni pericárdico. Corazón de tamaño normal, con relación VD/VI < 1. Leve ateromatosis aortocoronaria, sin cambios. Estabilidad de la oclusión completa de 21 mm de longitud del segmento proximal de la arteria subclavia izquierda, sin cambios. Existe adecuado contraste del segmento distal de la subclavia y arteria vertebral izquierdas, posiblemente por flujo retrógrado. Imágenes hipodensas en el lumen de las ramas de la arteria pulmonar para los segmentos basal lateral y basal posterior del lóbulo inferior derecho y los segmentos basal anteromedial y basal lateral del lóbulo inferior izquierdo, compatibles con trombos, no presentes en estudio previo. Tronco de la arteria pulmonar de aproximadamente 24 mm de diámetro. Adenopatía subcarinal de 11 mm de diámetro menor, sin cambios. Linfonodos calcificados en el hilio derecho y paraesofágico. No se aprecian lesiones óseas de carácter agresivo.

Impresión:
Tromboembolismo pulmonar bilateral segmentario de aspecto agudo, sin signos de sobrecarga ventricular derecha, no presente en estudio previo. Diminución de densidad de las opacidades en banda y nodulares en vidrio esmerilado bilaterales. Leve derrame pleural derecho, no visible en examen previo. Resto del estudio sin variación significativa.